Descripción de hallazgos:
Examen técnicamente adecuado, con buena opacificación de la arteria pulmonar y sus ramas. No se observan defectos de llene en el árbol arterial pulmonar compatibles con trombos. Tronco de la arteria pulmonar de 27 mm de diámetro. Cámaras cardiacas levemente aumentadas de tamaño, con relación VD/VI < 1. Pericardio sin alteraciones. Grandes vasos mediastínicos sin alteraciones. Linfonodos cervicales inferiores derechos y axilares bilaterales aumentados de tamaño, miden hasta 13 mm. Leve derrame pleural izquierdo. Árbol traqueo-bronquial principal permeable. Condensación atelectásica de ambos lóbulos inferiores, de mayor tamaño a izquierda. Esqueleto torácico sin lesiones.

Impresión:
Examen sin evidencias de tromboembolismo pulmonar. Condensación atelectásica bibasal. Leve derrame pleural izquierdo. Adenopatías cervicales inferiores derechas y axilares bilaterales.